Tomografía computada de tórax
Hallazgos: Examen técnicamente adecuado, con buena opacificación de la arteria pulmonar y sus ramas. No se observan defectos de llene en el árbol arterial pulmonar compatibles con trombos. Tronco de la arteria pulmonar de calibre normal mide 28 mm. Cámaras cardíacas de tamaño aumentado con relación VD/ VI menor a 1. Ateromatosis cálcica arterias coronarias. No se observa derrame pericárdico. Leve derrame pleural derecho. Aorta elongada, con dilatación segmentaria del arco aórtico, que mide 38 x 37 mm, sin variación respecto estudio previo. Ateromatosis aórtica y vasos supraaórticos. No se observa adenopatías mediastínicas. Árbol traqueo- bronquial principal permeable. No se observa focos de condensación ni nódulos sospechosos. Nódulo calcificado basal izquierdo, benigno. Atelectasia basal derecha. Densidades lineales pleuroparenquimatosas periféricas y pequeño nódulo de aspecto residual a derecha. Esqueleto torácico sin lesiones traumáticas ni destructivas. Bocio tiroideo, sin cambios. Aerobilia.
Impresión: Examen sin evidencia de tromboembolismo pulmonar. Leve derrame pleural derecho. Cardiomegalia. Dilatación del arco aórtico, sin variación respecto estudio previo. Ateromatosis aorto-coronaria y vasos supraaórticos.